DESCRIPCIÓN DE HALLAZGOS: Vía aérea principal permeable. No se observa focos de condensación, tampoco derrame pleural. Pequeños nódulos calcificados bilaterales, benignos. Los dos pequeños nódulos pulmonares izquierdos, de 2 y 4 mm, no han cambiado; no han aparecido otros nódulos. Grandes vasos mediastínicos permeables. Reservorio de quimioterapia subcutáneo pectoral derecho, con extremo de catéter en vena cava superior. Corazón de tamaño normal, no se observa derrame pericárdico. Cambios quirúrgicos de esófago - entero anastomosis. No se identifican adenopatías. Sin lesiones óseas de carácter agresivo.